Hallazgos:
Examen técnicamente limitado, con una opacificación subóptima de la arteria pulmonar y sus ramas, sin embargo, se logra identificar defecto s de llene a nivel de la bifurcación de la arteria pulmonar, de tipo laminar, con extensión a las ramas derecha e izquierda, con compromiso de ramas para los segmentos apical y anterior del LSD y apicoposterior y anterior del LSI. Tronco de la arteria pulmonar de 31 mm de diámetro. Cámaras cardiacas de tamaño conservado, con relación VD/VI < 1. Grandes vasos mediastínicos con disposición normal. No se observan linfonodos mediastínicos aumentados de tamaño. Mínima cantidad de derrame pericárdico laminar. No hay derrame pleural ni neumotórax. Árbol traqueo-bronquial principal permeable. Bandas atelectásicas bibasales. Pequeña opacidad sugerente de relleno alveolar en el segmento superior del lóbulo inferior derecho. Esqueleto torácico con cambios degenerativos multisegmentarios. Fracturas costales bilaterales, algunas sin signos de consolidación avanzada.

Impresión diagnóstica:
Tromboembolismo pulmonar bilateral. Leve aumento del diámetro de la arteria pulmonar, sugerente de hipertensión pulmonar. Atelectasias bibasales. Pequeño foco de condensación en LID.